Antecedentes clínicos: Trauma torácico. Derrame pleural más atelectasia de lóbulo inferior derecho.
Hallazgos: Tráquea y bronquios principales permeables. No se observa neumotórax. Moderado derrame pleural bilateral, con densidad líquida y mayor a derecha, Oclusión distal del lumen bronquial de los segmentos basales de ambos lóbulos inferiores, asociada a imagen de condensación - atelectasia lobar inferior derecha y casi completa del lóbulo inferior izquierdo. Bandas parenquimatosas atelectásicas y tenues opacidades en vidrio esmerilado en el segmento superior del lóbulo inferior izquierdo, posiblemente por hipoinsuflación. No se observan nódulos pulmonares sospechosos. Engrosamiento septal liso algo más prominente en lóbulos superiores, sugerente de congestión pulmonar. Mínima cantidad líquido pericárdico. Grandes vasos mediastínicos de calibre y trayecto conservados. No se identifican linfonodos mediastínicos aumentados de tamaño. Fracturas costales de aspecto reciente de la 10ª y 11ª costilla izquierdas, ambas en dos partes y algo desplazadas.
Impresión: Condensación de aspecto atelectásica de ambos lóbulos inferiores asociado a moderado derrame pleural bilateral. Signos de congestión pulmonar. Fracturas costales izquierdas de aspecto reciente.